TC DE TÓRAX

HALLAZGOS:
Se logra adecuado contraste de la arteria pulmonar y sus ramas. La arteria del lóbulo medio se encuentra disminuida de calibre y sin opacificación con el medio de contraste, asociado a disminución del volumen lobar y opacidad periferica aplanada compatible con secuela de infarto en el segmento medio. Pequeño defecto de llene lineal en arteria subsegmentaria basal derecha. Arterias mamarias internas asimétricas, por dilatación y tortuosidad de la derecha, la cual da origen a varios vasos finos transpleurales en lóbulo medio, que corresponden a colaterales hacia la circulación bronquial. El tronco de la arteria pulmonar mide 26 mm de diámetro. Aorta de trayecto normal, mide 37 mm diámetro en la aorta ascendente. El cayado y aorta descendente son de calibre normal Corazón de tamaño normal. Relación VD/VI menor a uno. Arterias bronquiales nacen de aorta descendente proximal, mantienen calibre normal. Árbol traqueobronquial y bronquios principales permeables. No se identifican focos de condensación ni nódulos. La opacidad del parénquima pulmonar es homogénea. Finas bandas subpleurales bibasales, probablemente en el contexto de fenómenos de hipoventilación. Linfonodos mediastínicos menores de 10 mm.

IMPRESIÓN:
Secuelas de tromboembolismo con oclusion de rama lobar del lóbulo medio y pequeño defecto de una arteria subsegmentaria del LID. Colaterales sistémicas de la mamaria interna derecha. Examen sin evidencias de tromboembolismo pulmonar agudo. Ectasia de la arteria aorta ascendente.